TC de tórax
Hallazgos: Corazón y grandes vasos del mediastino de calibre y trayecto normal, no observo adenopatías mediastínicas. Superficies pleurales, pericardio sin alteraciones. La vía aérea central es de calibre normal, no hay bronquiectasias ni lesiones luminales. Parénquima pulmonar de volumen y arquitectura normales, pequeñas opacidades centrolobulillares en lóbulos superiores. Nódulo mal delimitado, de aproximadamente 4 mm en el lóbulo superior izquierdo (imagen 75). Nódulo en vidrio esmerilado, de 4 mm en el lóbulo inferior izquierdo (imagen 148). Mínimo enfisema paraseptal en lóbulos superiores. No se demostró lesiones óseas sospechosas. Hallazgos: Pequeños nódulos pulmonares de naturaleza indeterminada. Signos de bronquiolitis respiratoria, y mínimo enfisema.